Informe de TC de tórax
Hallazgos: Examen limitado por artefacto de movimiento respiratorio y adquisición en espiración. Vía aérea central permeable. No hay derrame pleural ni pericárdico. Silueta cardíaca levemente aumentada de tamaño. Calcificación severa de las arterias coronarias. Pulmones poco insuflados, opacidad en vidrio esmerilado basal posterior, posiblemente hipo ventilatoria. No observo imagen de condensación. Enfisema leve paraseptal. No hay adenopatías mediastínicas. Varices esofágicas en torno al tercio distal. Fractura no desplazada del arco costal tercer arco costal anterior derecho. Deformidad por acuñamiento anterior del cuerpo vertebral L1.
Impresión: Ateromatosis aortocoronaria. Varices esofágicas. Fractura vertebral flexo compresiva, fractura costal derecha.